TC de tórax

Hallazgos:
Tráquea y bronquios principales permeables. Nódulo de 5 mm segmento ápico-posterior del lóbulo superior izquierdo. Nódulo de 6 mm segmento anterior de este mismo lóbulo. Nódulo de 4 mm del segmento lateral del lóbulo medio. Estos nódulos descritos ya estaban presentes en el estudio previo y no han variado significativamente. No se observa nuevos nódulos pulmonares. Elevación del hemidiafragma derecho con atelectasia pasiva de ese lóbulo inferior. Aorta y arteria pulmonar de calibre normal, calcificaciones aórticas y coronarias. Corazón de tamaño normal. No observo derrames pleural ni pericárdico ni adenopatías mediastínicas.

Impresión:
Nódulos pulmonares, estables. Elevación del hemidiafragma derecho. Ateromatosis aortocoronaria.